Hallazgos: Tráquea y bronquios fuentes permeables. Foco de condensación en el segmento posterior del lóbulo superior derecho, con una cavitación central. Persiste el nódulo pulmonar sólido irregular en el segmento apical del lóbulo superior derecho, de aproximadamente 9 mm de diámetro máximo, sin imagen actual de cavitación. Bandas parenquimatosas basales izquierdas, de aspecto residual. Superficies pleurales y pericardio sin alteraciones. Corazón de tamaño normal. Grandes vasos mediastínicos de trayecto y calibre normales. No se observa linfonodos mediastínicos aumentados de tamaño. Reservorio de quimioterapia en región pectoral izquierda con catéter venoso con su extremo distal en la vena cava superior. No se observa lesiones óseas traumáticas ni destructivas.
Impresión: Foco de condensación en lóbulo superior derecho, con cavitación central. Nódulo pulmonar en lóbulo superior derecho.